HALLAZGOS: Tráquea y bronquios principales permeables, de calibre normal. Ascenso del hemidiafragma derecho y atelectasia pasiva del lóbulo inferior y lóbulo medio, sin cambios respecto a examen previo. No se observa condensaciones ni nódulos sospechosos. No se observa derrame pleural. Aorta torácica y arteria pulmonar de calibre conservado. Corazón de tamaño normal. No se observa adenopatías hiliares o mediastínicas. Falta de representación de las venas braquiocefálicas, yugulares y subclavias y stent venoso izquierdo trombosado, ya descritos en exámenes previos. Circulación colateral por la pared torácica y el mediastino hacia la vena ácigos. Estructura ósea sin lesiones destructivas.
IMPRESIÓN: Examen sin cambios al comparar con estudio previo.